Tomografía computada de tórax
Hallazgos: Árbol traqueo-bronquial principal permeable. No se observan imágenes de condensación ni nódulos sospechosos. Atelectasia parcial de ambos lóbulos inferiores y de la língula. Superficies pleurales y pericardio sin alteraciones. Corazón de tamaño normal. Calcificaciones en vasos coronarios izquierdos. Grandes vasos mediastínicos de trayecto y calibre normales. Escasas placas calcificadas en arco de la aorta. No se observa linfonodos mediastínicos aumentados de tamaño. Esqueleto torácico sin lesiones traumáticas ni infiltrativas evidentes. Defecto diafragmático central e izquierdo, de similar tamaño con respecto del control previo, con herniación al tórax de tejido adiposo, estómago, unión gastroesofágica, primera porción del duodeno y parte del colon transverso, determinando desplazamiento anterior y a derecha de las estructuras mediastínicas, sin cambios significativos.
Impresión diagnóstica: Hernia diafragmática, sin cambios significativos. Ateromatosis aorto- coronaria.